TC de tórax

Hallazgos:
En el mediastino y los hilios se observa un extenso compromiso adenopático, que se distribuyen todos los compartimentos, con tendencia a formar conglomerados de gran tamaño, de hasta 4.5 cm de diámetro en el eje axial, que envuelven las estructuras broncovasculares. La arteria pulmonar del lóbulo superior derecho se observa obliterada en su región proximal. La arteria del lóbulo inferior y lóbulo medio están disminuidas de calibre, y en menor magnitud arterias lobares izquierdas. No se observan trombos sugerentes embolía. Grandes vasos del mediastino de trayecto y calibre normal. Adenopatías descritas también se extiende por la regiones retrocrurales, para cardíacas y de la cadena mamaria derecha. Adenopatías cervicales grandes. Corazón aumentado de tamaño a expensas de las cavidades izquierdas. Prótesis valvular mitral. Aorta torácica de trayecto y calibre normal. Derrame pleural bilateral leve. Catéter de drenaje pleural en hemitórax derecho. Atelectasia de los lóbulos inferiores asociado al derrame. Neumotórax derecho marginal. Disminución de calibre de bronquios para el lóbulo inferior derecho y lóbulo medio, leve disminución de calibre de la tráquea. Engrosamiento bronquial y extenso engrosamiento de septos interlobulillares en el hemitórax derecho, mayor en el lóbulo superior. Numerosos nódulos pulmonares bilaterales de distintos tamaños, de hasta 13 mm de diámetro. Foco de condensación del segmento posterior del lóbulo superior derecho, con vidrio esmerilado adyacente. Suturas metálicas esternales.

Impresión:
Extensas adenopatías torácicas y cervicales, que impresionan corresponder a una enfermedad linfoproliferativa. No se observan signos tromboembolismo pulmonar. Obliteración de arteria del lóbulo superior derecho disminución de calibre de arteria para el lóbulo medio y lóbulo inferior derecho. Leve derrame pleural bilateral. Neumotórax marginal derecho. Numerosos nódulos pulmonares bilaterales y engrosamiento intersticial pulmonar, compatibles con un compromiso secundario. Condensación del lóbulo superior derecho que puede corresponder a hemorragia o un compromiso inflamatorio a este nivel.